INFORME DE TC DE TÓRAX
DESCRIPCIÓN DE HALLAZGOS: Examen técnicamente limitado, con opacificación subóptima de la arteria pulmonar y sus ramas principales, en estas condiciones: No se observan defectos de llene en el árbol arterial pulmonar compatibles con trombos. Tronco de la arteria pulmonar de 27 mm de diámetro. Cámaras cardíacas de tamaño conservado, con relación VD/VI < 1. Grandes vasos mediastínicos de trayecto y calibre normal. Adenopatías paratraqueales inferiores, subcarinales e hiliares bilaterales de hasta 14 mm. Superficies pleurales y pericardio sin alteraciones. Árbol traqueo-bronquial principal permeable. Múltiples focos en vidrio esmerilado y de condensación parcheados, de distribución periférica y peribroncovascular, algunos de morfología redondeada, que comprometen todos los lóbulos pulmonares. Esqueleto torácico sin lesiones de aspecto agresivo. Esteatosis hepática.
IMPRESIÓN: AngioTC técnicamente limitado, en estas condiciones no hay evidencia de tromboembolismo pulmonar lobar o segmentario. Hallazgos pulmonares altamente sugerentes de neumonía por COVID-19. Adenopatías mediastínicas e hiliares de aspecto reactivo. Esteatosis hepática.